TOMOGRAFÍA COMPUTADA DE TÓRAX
DESCRIPCIÓN DE HALLAZGOS: Examen con adecuada opacificación del tronco de la arteria pulmonar y sus ramas, sin identificarse defectos de llene compatibles con trombos. Vía aérea principal permeable. Enfisema paraseptal leve y centroacinar moderado. No se observan focos de condensación. Dos nódulos sólidos de 3 mm en el lóbulo medio, uno en el segmento medial (imagen 271) y otro en el segmento lateral (imagen 297). No se identifica derrame pleural ni neumotórax. Corazón de tamaño normal. No se observa derrame pericárdico. Grandes vasos mediastínicos de calibre normal, permeables. Ateromatosis aórtica. No se observan adenopatías. No se aprecian lesiones óseas de aspecto agresivo. Nefrolitiasis izquierda de 3 mm en el tercio superior, no obstructiva.
IMPRESIÓN: Examen sin evidencia de tromboembolismo pulmonar. Leve enfisema pulmonar. Pequeña nefrolitiasis izquierda no obstructiva. Ateromatosis aórtica.